TC DE TÓRAX

HALLAZGOS:
Árbol traqueo bronquial principal permeable. Opacidades difusas parchadas en vidrio esmerilado de predominio periférico y peribroncovascular, bilaterales. No se observan nódulos. Superficies pleurales y pericardio sin alteraciones. Corazón de tamaño normal. Grandes vasos mediastínicos de trayecto y calibre normales. No se observan linfonodos aumentados de tamaño. Esqueleto torácico sin lesiones traumáticas o destructivas evidentes.

IMPRESIÓN DIAGNÓSTICA:
Consolidación parcheada en vidrio esmerilado que puede corresponder a una neumonia organizada y eventualmente una neumonia eosinófila crónica.